Tomografía computada de tórax
Hallazgos: Traquea y bronquios permeables. Engrosamiento bronquial basal bilateral. Opacidades en vidrio esmerilado parcheado bilateral, de predominio central y en las bases. Leve enfisema paraseptal en lóbulos superiores. Condensación en el segmento basal posterior derecho. Atelectasias lineales subsegmentarias bibasales. Mínimo derrame pleural derecho. Corazón de tamaño normal. Pericardio sin alteraciones. Leve dilatación del tronco de la arteria pulmonar, mide 31 mm. Placas de ateroma calcificadas en aorta, ramas supraaórticas y arterias coronarias. Adenopatías paratraqueales superior e inferior derecha, paratraqueal inferior izquierda, paraaórticas, subaórticas y subcarinales. No se observa lesiones óseas destructivas. Colelitiasis.
Impresión: Hallazgos compatibles con hemorragia alveolar difusa, probablemente en el contexto de su enfermedad de base. Leve enfisema pulmonar. Condensación en el segmento basal posterior derecho. Adenopatias mediastínicas. Ateroesclerosis de aorta, ramas supraaórticas y arterias coronarias. Colelitiasis.